TC DE TÓRAX

HALLAZGOS:
Árbol tráqueo-bronquial principal permeable. Pulmones bien insuflados, con atelectasias subsegmentarias bibasales No se observan imágenes de condensación ni nódulos mayores de 4 mm. No se observa derrame pleural ni neumotórax. Leve dilatación de la aorta ascendente, mide 42 mm. Placas ateromatosas calcificadas en arco aortico. No se observa linfonodos mediastínicos aumentados de tamaño. Corazón de tamaño normal. Múltiples lesiones osteoliticas mas numerosas y evidentes en cuerpos vertebrales de columna dorsal y 7ma y 10ma costillas derechas, la mayor de ellas a nivel de T8 que compromete casi la totalidad del cuerpo vertebral asociado a componente de partes blandas, sin colapso de éste.

IMPRESIÓN DIAGNÓSTICA:
Múltiples lesiones osteolíticas compatibles con implantes secundarios. Leve dilatación de la aorta ascendente. Atelectasias subsegmentarias bibasales. Ateromatosis cálcica aórtica.